TOMOGRAFÍA COMPUTADA DE TÓRAX

DESCRIPCIÓN DE HALLAZGOS:
Examen con artefacto de moteado cuántico, lo que degrada la calidad del estudio. Adecuada opacificación de la arteria pulmonar y sus ramas. Dudosos defectos de llene lineales en ambas ramas segmentarias para los lóbulos inferiores, de disposición periférica, las cuales no dilatan el vaso a este nivel. Tronco de la arteria pulmonar de 30 mm de diámetro. Cámaras cardiacas aumentadas de tamaño en forma global, con relación VD/VI < 1. Grandes vasos mediastínicos sin alteraciones. No se observan linfonodos mediastínicos aumentados de tamaño. Superficies pleurales y pericardio sin alteraciones. Árbol traqueo-bronquial principal permeable. Patrón en mosaico en ambos campos pulmonares, sin una distribución predominante en torno a la vasculatura arterial pulmonar segmentaria ni asociado a la presencia de bronquiectasias u alteración de la vía aérea periférica. Atelectasias subsegmentarias basales izquierda. Esqueleto torácico sin lesiones.

IMPRESIÓN:
Dudosos defectos de llene en ambas arterias lobares inferiores, que pueden corresponder a trombos de aspecto crónico, sin embargo, dadas las condiciones del estudio, no se puede descartar que este hallazgo sea artefactual. Leve dilatación del tronco de la arteria pulmonar, lo que puede reflejar hipertensión pulmonar. Cardiomegalia. El patrón en mosaico presente en el parénquima pulmonar, puede estar en el contexto de fenómenos hipoventilatorios.